Descripción de hallazgos: Examen técnicamente adecuado, con buena opacificación de la arteria pulmonar y sus ramas. No se observan defectos de llene en el árbol arterial pulmonar compatibles con trombos. Tronco de la arteria pulmonar de 29 mm de diámetro. Cámaras cardiacas de tamaño conservado, con relación VD/VI < 1. Placas de ateroma calcificado del arco aórtico y aorta descendente. No se identifican flaps de disección, hematomas ni sangrado activo. Calcificación del anillo de la válvula mitral. Linfonodos para-aorticos y pretraqueales hasta 11 mm. Imagen de aire adyacente al esófago del mediastino superior, que pudiese corresponder a un divertículo esofágico. Superficies pleurales y pericardio sin alteraciones. Árbol traqueo-bronquial principal permeable. Pulmones insuflados, sin imágenes de condensación ni nódulos. Atelectasias subsegmentarias bibasales. Esqueleto torácico sin lesiones.
Impresión: Examen sin evidencias de síndrome aórtico agudo. Linfoadenopatías mediastínicas, inespecíficas. Atelectasias subsegmentarias bibasales.